TC de tórax
Descripción de hallazgos: Árbol tráqueo-bronquial principal permeable. Grandes vasos mediastínicos de trayecto y calibre normal. Tronco de arteria pulmonar de calibre normal, mide 23mm. Pulmones bien insuflados. Hacia ambas bases se identifica un patrón reticular de alta densidad y condensación basal posterior derecha, también con calcificaciones. Nódulo con calcificación central de 7 mm en el segmento basal lateral del LID, de aspecto benigno. Nódulo de 6 mm en el segmento medial del LMD. Nódulo de 8 mm en el segmento apical del LSD. Nódulo de 3mm en el segmento lingular inferior. Leve derrame pleural bilateral, mayor a derecha. Adenopatías cervicales anteriores de hasta 22mm, hiliares bilaterales, subcarinales, periesofagicas y paravertebrales, de hasta 15mm. Corazón de tamaño normal. Leve derrame pericardico. Calcificaciones parietales de arco aortico y coronarias. Múltiples lesiones líticas vertebrales dorsales, con compromiso de canal raquídeo.
Impresión: Nódulos pulmonares bilaterales. Leve derrame pleural bilateral y pericardico. Adenopatías cervicales y mediastínicas. Lesiones líticas vertebrales. Ateromatosis calcica aortica. Condensaciones calcificadas pulmonares bibasales.